Tomografía computada de tórax
Hallazgos: Examen técnicamente adecuado, con buena opacificación de la arteria pulmonar y sus ramas. Se observa un defecto de llene excéntrico en la rama pulmonar principal derecha compatible con trombo, el cual muestra extensión hacia algunas ramas segmentarias del lóbulo inferior derecho. Tronco de la arteria pulmonar de 27 mm de diámetro. Cámaras cardiacas de tamaño conservado, con relación VD/VI < 1. Calcificación del anillo mitral. Grandes vasos mediastínicos sin alteraciones. Ateromatosis cálcica aórtica y de troncos supraórticos. Linfonodos subcarinales de hasta 8 mm. Pericardio sin alteraciones. Árbol traqueo-bronquial principal permeable. Persisten las opacidades reticulares intralobulilares, que determinan un aspecto de panal, con bronquiectasias por tracción que comprometen la periferia de los segmentos basales de ambos lóbulos inferiores, compatible con áreas de fibrosis, que impresiona sin cambios respecto a examen previo. No se observa derrame pleural. Signos de esternotomía, con suturas metálicas continuas.
Impresión diagnóstica: Tromboembolismo pulmonar de la rama principal de la arteria pulmonar derecha y algunas ramas segmentarias del LID, de cronicidad indeterminada, sin signos de sobrecarga ventricular. Enfermedad pulmonar difusa fibrosa asociada a colagenopatía, sin cambios.